TC de tórax

Hallazgos:
Árbol traqueo-bronquial principal permeable. Engrosamiento bronquial de predominio en lóbulos inferiores. En el segmento apicoposterior del lóbulo superior izquierdo se ha hecho evidente una lesión cavitada de pared engrosada de forma irregular, asociada a halo de vidrio esmerilado que mide 50 x 35 mm aproximadamente, que infiltra la pleura y el espacio extrapleural adyacentes, asociado a destrucción de patrón mixto y reacción perióstica agresiva del 4to al 8vo arcos costales posteriores, no visible en estudio previo. Opacidades reticulares subpleurales bilaterales de predominio basal, asociado a bronquiolectasias por tracción, sin cambios significativos respecto estudio previo. No se observa panal. Leve enfisema pulmonar paraseptal. Atelectasia redonda basal posterior en el lóbulo inferior izquierdo, parcialmente calcificada, de mayor tamaño respecto estudio previo. No se observa derrame pleural significativo. Corazón de tamaño normal. Pericardio fino. Tronco de la arteria pulmonar aumentado de tamaño, mide 33 mm. Aorta torácica de calibre normal y permeable. Placas de ateroma calcificadas aortocoronaria. Resto del los grandes vasos mediastínicos sin alteraciones. Adenopatías hiliares izquierdas de hasta 13 mm, subaórticas de hasta 17 mm, paratraqueales inferiores izquierda de hasta 24 mm, paratraqueales inferiores derechas de hasta 20 mm y subcarinales de hasta 25 mm. Nódulos hipodensos renales derechos, posiblemente quistes, sin cambios. Divertículos en las porciones visibles del colon, sin signos de complicación. Vesícula biliar en porcelana.

Impresión:
Lesión de aspecto neoplásico del segmento apicoposterior del lóbulo superior izquierdo con compromiso infiltrativo de la pleura parietal, espacio extrapleural y desde al 4to al 8vo arcos costales posteriores adyacentes, asociado a adenopatías hiliares y mediastínicas según lo descrito. Atelectasia redonda parcialmente calcificada basal izquierda de mayor tamaño. Signos de enfermedad pulmonar difusa con fibrosis y leve enfisema pulmonar, sin cambios significativos. Resto del estudio sin cambios significativos.